TC de tórax

Hallazgos:
Vía aérea principal permeable. No se observa focos de condensación ni nódulos pulmonares de aspecto sospechoso. Nódulo sólido de 4 mm en el segmento apical del lóbulo superior derecho (imagen 59). Nódulo sólido de 5 mm en el segmento basal lateral del lóbulo inferior derecho (imagen 152). Otro nódulo en el mismo segmento de 6 mm (164) y un pequeño nódulo de 5 mm en el segmento superior del lóbulo inferior derecho (145). Opacidades de aspecto hipoventilatorio bibasales. Pequeño quiste aéreo subpleural de 9 mm en el segmento basal lateral del lóbulo inferior izquierdo, inespecífico. No se observa derrame pleural. Superficie pleural lisa. Grandes vasos mediastínicos permeables y de calibre normal. Placas de ateroma parcialmente calcificadas parietales aórticas. Corazón levemente aumentado de tamaño. Linfonodos paracardíacos derechos aumentados de tamaño hasta 6 mm. No se observa lesiones óseas infiltrativas torácicas.

Impresión:
Pequeños nódulos pulmonares derechos de naturaleza indeterminada. Adenopatías paracardíacas derechas. Ateromatosis aórtica.